TC de tórax

Antecedentes clínicos:
CA de próstata. Obs CA gástrico.

Hallazgos:
Tráquea y bronquios permeables. No se observan focos de condensación ni nódulos sospechosos. Opacidades lineales basales bilaterales asociado a calcificaciones dendriformes. No se observan signos inflamatorios o panalización. Superficies pleurales sin engrosamientos o derrame. Dilatación de la aorta ascendente. La raíz mide 46 mm en la región sinusal y la aorta ascendente 41 mm. La aorta descendente mide 30 mm. Tronco de la arteria pulmonar de calibre conservado, mide 29 mm. Placas de ateroma en la pared aórtica y en arterias coronarias. Corazón de tamaño normal. No se observan adenopatías mediastínicas o hiliares. Linfonodos cervicales inferiores axilares normales. Estructura ósea sin lesiones destructivas o infiltrativas.

Impresión diagnóstica:
Examen sin hallazgos sugerentes de diseminación en el tórax. Calcificaciones distróficas en las bases pulmonares. Dilatación de aorta ascendente. Aterosclerosis aórtica y coronaria